TC de tórax
Hallazgos: Se logra adecuada opacificación de arteria pulmonar y sus ramas segmentarias. No se observan defectos de llene luminales sugerentes de trombos. Arteria pulmonar de calibre normal (26 mm) a nivel de la bifurcación. Cámaras cardiacas de tamaño normal, sin desviación septal y con relación VD/VI menor a 1. Grandes vasos mediastínicos de trayecto y calibre normal. Árbol tráqueo-bronquial principal permeable. Pulmones bien insuflados. En segmentos basales posteriores de los lóbulos inferiores, se observan áreas de panalización o enfisema asociado a fibrosis. Áreas de engrosamiento intralobulillar de predominio periférico, bilateral, asociado a bronquiolectasias por tracción. No se identifica derrame pleural ni neumotórax. No se observa linfonodos mediastínicos aumentados de tamaño.
Impresión diagnóstica: Examen sin evidencias de tromboembolismo pulmonar actual. Enfermedad pulmonar difusa, con elementos de fibrosis, sin atributos de especificidad (patrón no típico de UIP).